TC DE TÓRAX

DESCRIPCIÓN DE HALLAZGOS:
Árbol tráqueo-bronquial principal permeable. Grandes vasos mediastínicos de trayecto y calibre normal. Placas de ateroma calcificadas en aorta y arterias coronarias. Opacidades en vidrio esmerilado y de relleno alveolar parcheadas, de predominio hacia tercio superior y medio de ambos campos campos pulmonares, algunos con clara distribución peribronquial o centrolobulillar Pulmones de volumen normal, con una alteración difusa, caracterizada por opacidades reticulares finas de predominio periférico y basal y áreas de panalización. Engrosamiento peribronquial. Nódulo de 5 mm en el segmento basal posterior derecho. No se observa derrame pleural. No se observa linfonodos mediastínicos aumentados de tamaño. Corazón de tamaño normal. Hernia hiatal pequeña y várices esofágicas. Signos de daño hepatico crónico.

IMPRESIÓN:
Compromiso alveolar multifocal posiblemente de naturaleza inflamatoria-infecciosa. Signos de enfermedad pulmonar difusa con elementos de fibrosis. Se sugiere controlar una vez resuelto cuadro agudo. Nódulo pulmonar derecho de naturaleza indeterminada. Ateromatosis aórtica y de arterias coronarias.